TC DE TÓRAX

HALLAZGOS:
Árbol traqueo-bronquial principal permeable. No se identifican imágenes de condensación ni nódulos. Los cambios post actínicos del lóbulo superior derecho y del segmento basal posterior del lóbulo inferior derecho ya conocidos, caracterizado por bronquiectasias por tracción y retículo, mantienen similares características que en el estudio previo. Han aparecido algunas opacidades en vidrio esmerilado y nodulares mal delimitadas en la periferia del lóbulo superior derecho. Superficies pleurales y pericardio sin alteraciones. Corazón de tamaño normal. Grandes mediastínicos de calibre y trayecto conservados. No se identifican linfonodos mediastínicos aumentados de tamaño. Esqueleto torácico sin lesiones óseas traumáticas ni destructivas evidentes. Aumento de la cifosis dorsal. Espondilosis dorsal multisegmentaria con múltiples nódulos de su Schmörl. Nódulo calcificado tiroideo derecho. Cambios postquirúrgicos mamario y axilar derecho.

IMPRESIÓN:
Estudio sin evidencia de metástasis de primario conocido. Pequeñas opacidades nodulares y en vidrio esmerilado en el lóbulo superior derecho de aspecto inflamatorio.